TC de tórax

Hallazgos:
Árbol traqueobronquial principal permeable, Pulmones adecuadamente insuflados, no se identifican focos de condensación ni nódulos sospechosos. TenueS densidadES centrolobulillares, particularmente en lóbulos superiores. Leve enfisema paraseptal superior bilateral. No se identifica derrame pleural ni pericárdico. Grandes vasos mediastínicos sin alteraciones. Corazón de tamaño normal. No se identifican adenopatías mediastínicas ni hiliares. El estudio ventana ósea no muestra lesiones traumáticas ni destructivas.

Impresión:
Enfisema leve y tenues densidades centrolobulillares posiblemente por bronquiolitis respiratoria asociada a hábito tabáquico.